Tomografía computada de tórax

Descripción de hallazgos:
Tráquea con algunas secreciones móviles con la tos, se encuentra permeable al igual que los bronquios principales. Pulmones adecuadamente insuflados. No se observan focos de condensación. Nódulos pulmonares bilaterales calcificados menores de 3 mm. Pequeñas atelectasias subsegmentarias basales izquierdas. Pleuras y pericardio normales. Corazón de tamaño normal. Grandes vasos mediastínicos de calibre y trayecto conservado. Ateromatosis aorto-coronaria y de vasos supraaórticos. Linfonodos hiliares y mediastínicos de tamaño y características normales. Esqueleto torácico sin lesiones traumáticas ni infiltrativas evidentes. Imagen renal derecha redondeada de 10 mm y otra hepática de 17 mm, ambas de aspecto quístico.

Impresión diagnóstica:
Ateromatosis aorto-coronaria y de troncos supraaórticos. Imagen renal derecha y hepática de aspecto quístico.